INFORME DE TC DE TÓRAX
DESCRIPCIÓN DE HALLAZGOS: Árbol traqueo-bronquial principal permeable. No se observan focos de condensación. Nódulo del lóbulo superior derecho de 6 mm (imagen 124). Nódulo del lóbulo superior derecho de 7 mm (imagen 136). Nódulo del lóbulo inferior izquierdo de 5 mm (imagen 198). Estos nódulos descritos al igual que otros de menor tamaño permanecen estables, y no se han agregado nuevos nódulos respecto a estudio precedente. Nódulo del lóbulo inferior derecho de 8 mm (imagen 200) que en estudio previo medía 6 mm. Corazón de tamaño normal. No se observa derrame pericárdico. Grandes vasos mediastínicos sin variación. No se observa engrosamiento ni derrame pleural. No se observan linfonodos hiliares ni mediastínicos aumentados de tamaño. Catéter subcutáneo supraclavicular izquierdo con su extremo distal en vena cava superior. Esqueleto torácico sin evidencias de lesión traumática ni destructiva.
IMPRESIÓN: Nódulos pulmonares, la mayoría estables, un nódulo del lóbulo inferior derecho ha aumentado levemente de tamaño.